Descripción de hallazgos:
Tráquea y bronquios principales permeables. Persisten, de menor cuantía, las bronquiectasias cilíndricas asociadas a impactacion mucosa, opacidades centrolobulillares, algunas con morfología en Árbol en brote de predominio en língula, lobulo medio y lobulo inferior derecho. No se observan focos de condensación cavitados en este control. El foco de relleno alveolar adosado a la cisura en el segmento basal anterior del lobulo inferior derecho ha disminuido significativamente de tamaño, mide hasta 16 mm, no se observa necrosis en este estudio sin contraste. Grandes vasos mediastínicos de trayecto y calibre normal. No se observa derrame pleural. No se observa linfonodos mediastínicos aumentados de tamaño. Corazón de tamaño normal.

Impresión:
El examen muestra disminución de tamaño de la masa necrotica del lobulo inferior derecho y de las bronquiectasisas asociadas a arbol en brote y nódulos centrolobulillares.